Tomografía computada de tórax
Hallazgos: Tráquea y bronquios principales permeables. Leve engrosamiento bronquial bilateral. Pulmones adecuadamente insuflados. No se observan imágenes de condensación ni nódulos pulmonares mayores de 5 mm. Mínimo enfisema paraseptal a derecha. Tenues opacidades en vidrio esmerilado en las regiones superiores de ambos pulmones. Superficie pleural y pericárdica sin alteraciones. Corazón y cámaras cardíacas de tamaño normal. Aorta y grandes vasos mediastínicos de trayecto habitual. El tronco de la arteria pulmonar es de calibre en límite superior normal, mide 30 mm. La relación arteria pulmonar - Aorta es mayor de 1. No se identifican linfonodos mediastínicos e hiliares mayores de 10 mm. Leve espondilosis dorsal. En las imágenes visibles del abdomen se identifica una pequeña lesión hipodensa hepática en el segmento VIII de 7 mm, indeterminada y placas de ateroma calcificadas en el trayecto de la aorta abdominal. Cicatrices renales bilaterales mayor a izquierda.
Impresión diagnóstica: Engrosamiento bronquial bilateral asociado a tenue enfisema paraseptal en contexto de hábito tabáquico. Signos de bronquiolitis respiratoria. Dilatación del tronco de la arteria pulmonar, sugerente de algún grado de hipertensión pulmonar.